INFORME DE TC DE TÓRAX

HALLAZGOS:
Árbol traqueo-bronquial principal permeable. Cicatrices lineales con material de sutura en lóbulo superior izquierdo e inferior derecho, sin áreas de engrosamiento. No se observan imágenes de condensación. Opacidad seudonodular subpleural de 4mm, en el segmento basal anterior del lóbulo inferior derecho (imagen 206). No se demostró nódulos sospechosos. No se observa derrame pleural ni pericárdico. Corazón de tamaño normal. Grandes vasos mediastínicos de calibre y trayecto conservados. No se observan linfonodos mediastínicos aumentado de tamaño. Esqueleto torácico sin lesiones traumáticas ni infiltrativas. Reservorio de quimioterapia en región pectoral izquierda con extremo distal del catéter insinuado en vena cava superior.

IMPRESIÓN:
Cambios quirúrgicos en campo pulmonar derecho.